TC de tórax

Descripción de hallazgos:
Aorta torácica permeable de trayecto tortuoso, con dilatación fusiforme del cayado aórtico de 75 mm en su eje mayor, y de aorta descendente de 55 mm en su eje mayor, compatible con aneurismas parcialmente trombosado. El aneurisma nace a 15 mm del origen de la subclavia izquierda y mide en su totalidad 24 cms de extensión. Múltiples placas ateromatosas parietales calcificadas aórticas, así como en troncos supraaórticos y en arterias coronarias. Aumento de calibre de la aorta ascendente hasta 48 mm. Anillo aórtico de 28 mm. Región sinusal de 45 mm. Región sinotubular de 35 mm. Origen de los troncos supraaórticos permeables. La arteria subclavia izquierda, mide 17 mm. Tronco de la arteria pulmonar de calibre normal, mide 20 mm. Corazón de tamaño conservado. Linfonodos mediastínicos de tamaño normal. Vía aérea principal permeable. Engrosamiento parietal de algunos bronquios segmentarios. Areas de enfisema paraseptal de predominio en los lóbulos superiores. No se observa focos de condensación. Nódulos pulmonares algunos de ellos poligonales ubicados en segmento anterior del lóbulo superior derecho, segmento anterior del lóbulo inferior derecho y segmento lingular, el mayor de ellos de 6 mm. No se observa derrame pleural ni neumotórax. Fractura costal antigua del 6to arco costal posterior

Impresión:
Aneurisma de aorta torácica que compromete el cayado y aorta descendente, parcialmente trombosado. Aneurisma de aorta ascendente con compromiso de raíz aórtica. Ateromatosis cálcica aórtica, de troncos supraaórticos y arterias coronarias. Nódulos pulmonares bilaterales de aspecto inespecífico. Enfisema pulmonar.